TC DE TÓRAX
HALLAZGOS: Árbol traqueo que principal permeable. No se identifican focos de condensación. Nódulo de 5 mm en el lóbulo inferior izquierdo (imagen 171). Bandas atelectásicas subsegmentarias basales posteriores bilaterales en la língula y en el segmento medial del lóbulo medio de similar extensión que estudio previo. Actualmente no se identifica derrame pleural- Leve a moderado derrame pericárdico. Persisten defectos de llene de la arteria pulmonar derecha y de la arteria lobar inferior izquierda, con extensión algunas de sus ramas, de menor magnitud que en estudio previo. El tronco de arteria pulmonar mide 28 mm. La relación arteria pulmonar aorta es mayor de 1. Se ha hecho evidente lesión nodular redondeada, de centro hipodenso en el hilio izquierdo, en estrecha relación con el bronquio para el lóbulo superior izquierdo, mide 20 mm. y otra en relación al hilio derecho en el lóbulo superior de 21 mm aorta torácica de trayecto y calibre conservado con placas de ateroma parietales en el cayado. Se evidencia una masa intracavitaria del aspecto antero septal del VD, con realce parcial con el uso de contraste, de mayor tamaño que en estudio de hace de 16 días, con extensión hacia el tracto de salida y la arteria pulmonar. Se asocia a dilatación de cavidades derechas. mide 53 x 48 x 51 mm. Algunas lesiones hipodensas de aspecto no agresivo de cuerpos vertebrales T7 a T11 compatibles con hemangiomas
IMPRESIÓN: Masa intracavitaria ventricular derecha, de aspecto neoplásico. Persistencia de los signos de tromboembolismo pulmonar agudo bilateral en evolución. Algunas de estas lesiones pueden ser de origen tumoral. Nódulos perihiliares y nódulo sólido en el lóbulo inferior izquierdo. Dilatación de la arteria pulmonar y de las cavidades derechas. Derrame pericárdico en leve a moderado